TC de tórax

Hallazgos:
Tráquea y bronquios permeables. Secreciones en la tráquea. Enfisema pulmonar de predominio centrolobulillar con algunas quistes enfisematosos aislados. Cambios cicatriciales en el lóbulo superior derecho, leve dilatación bronquial hacia la región más basal de este lóbulo. No se observan nódulos sospechosos. Leve aumento atenuación en vidrio esmerilado basal posterior mayor a derecha. Superficies pleurales normales, sin derrame. Dilatación de la aorta ascendente con un diámetro de hasta 42 mm. Gruesas calcificaciones parietales aórticas, de troncos supraaórticos y arterias coronarias. Dilatación aneurismática aorta descendente con diámetro máximo de 34 mm. Corazón aumentado de tamaño. Electrodos marcapasos con extremo en ventrículo y aurícula derecha. Arteria pulmonar de calibre conservado. No se observan linfonodos mediastínicos o hiliares aumentadas de tamaño. Moderada extensión del esófago torácico con contenido aéreo y escasa cantidad líquido. Cambios degenerativos de columna y barra de estabilización de columna lumbar parcialmente visible.

Impresión:
Sin hallazgos sugerentes enfermedad neoplásica. Enfisema pulmonar. Leves cambios cicatriciales en el pulmón derecho. Foco de aumento de atenuación en vidrio esmerilado de predominio basal derecho, inespecíficos, que podrían ser inflamatorios. Cardiomegalia. Aterosclerosis aórtica y coronaria. Dilatación de aorta ascendente y descendente